Tomografía computada de tórax

Descripción de hallazgos:
Adecuado contraste de la arteria pulmonar y sus ramas, presentan calibre normal, sin defectos endoluminales sugerentes de tromboembolismo. Tronco de la arteria pulmonar de calibre normal. Corazón de tamaño normal. No se observa derrame pericárdico. Aorta de calibre y trayecto normales. Catéter yugular derecho con extremo distal en vena cava superior. No hay evidencia adenopatías mediastínicas y axilares. Superficie pleural lisa, sin derrame. Vía aérea principal permeable. No se observa focos de condensación ni nódulos sospechosos. Esqueleto torácico sin lesiones destructivas. Diminución difusa del coeficiente atenuación hepática compatible con esteatosis.

Impresión:
Examen sin evidencias de tromboembolismo pulmonar.